Informe de TC de tórax
Hallazgos: Tráquea y bronquios principales permeables. Opacidad de densidad mixta, mal definida de 12 mm en segmento basal posterior de lóbulo inferior izquierdo (imagen 90), con estructuras bronquiales dilatadas en su espesor. No se visualizan otros nódulos mayores de 4 mm. Atelectasia cicatricial de la língula, con algunas bronquiectasias quisticas y varicosas. Banda atelectásica en segmento medial de lóbulo medio. Linfonodos mediastínicos de tamaño normal. Grandes vasos mediastínicos de trayecto y calibre normal. No se observa derrame pleural. Corazón de tamaño normal.
Impresión: Examen sin hallazgos sugerentes de fibrosis pulmonar. Nódulo pulmonar mixto en el lóbulo inferior izquierdo. Se sugiere control y si persiste considerarlo lesión sospechosa. Atelectasia cicatricial de la língula.